Hallazgos:
Adecuado contraste de la arteria pulmonar y sus ramas principales. No se observa defectos de llene sugerentes de trombos. La rama derecha de la arteria pulmonar y el tronco de la arteria pulmonar se encuentran aumentadas de calibre hasta 33 mm. Corazón aumentado de tamaño, a expensas de las cavidades izquierdas. Relación VD/VI menor a 1. Grandes vasos mediastínicos de trayecto normales. Placas de ateroma calcificadas en la pared de la aorta. Árbol tráqueo-bronquial principal permeable. Condensación del segmento superior del lóbulo inferior izquierdo, asociado a finas bandas atelectásicas basales derechas. Nódulo subpleural de 3 mm en segmento anterior del lóbulo superior izquierdo. Leve derrame pleural bilateral, mayor a derecha. No se observa linfonodos mediastínicos aumentados de tamaño. Marcapasos tricameral con electrodos en AD, VD y VI.

Impresión:
Examen sin evidencias de tromboembolismo pulmonar. Condensacion basal izquierda de aspecto neumonico. Cardiomegalia y signos de hipertensión pulmonar. Leve derrame pleural bilateral, mayor a derecha.